Tomografía computada de tórax
Hallazgos: Adecuado contraste de la arteria pulmonar y sus ramas. No se observa defectos de llene sugerentes de trombos. El tronco arteria pulmonar de calibre normal, mide 26 mm. Corazón de tamaño normal, no se observa derrame pericárdico. Aorta torácica permeable. Discreta dilatación de la aorta descendente proximal, inespecífica. No se observa derrame pleural y adenopatías. Pequeña hernia hiatal por deslizamiento. Vía aérea principal permeable. No se observa focos de condensación ni nódulos pulmonares. Esqueleto torácico sin lesiones.
Impresión: Sin evidencia de tromboembolismo pulmonar.